TC de tórax
Descripción de hallazgos: Árbol traqueo-bronquial principal permeable. No se observa imágenes de condensación ni nódulos sospechosos. Atelectasias subsegmentarias en lóbulos inferiores y lóbulo medio. Leve derrame pleural izquierdo. Corazón de tamaño normal. No se observa derrame pericárdico. Grandes vasos mediastínicos de trayecto y calibre normales. No se observa linfonodos mediastínicos aumentados de tamaño. Esqueleto torácico sin lesiones traumáticas ni destructivas.
Impresión: Leve derrame pleural izquierdo.